Informe de TC de tórax
Descripción de hallazgos: Examen con artefactos de movimiento, que disminuye la calidad del examen. Árbol traqueobronquial principal permeable. Pulmones hipoinsuflados, se identifican múltiples focos de condensación y algunas áreas de vidrio esmerilado que comprometen todos los segmentos pulmonares, presentan distribución peribroncovascular y periférica, algunos de ellos de morfología redondeada. Superficies pleurales sin alteraciones. Leve derrame pericárdico. Corazón de tamaño normal. Dilatación del tronco de la arteria pulmonar, mide 38 mm No se identifican linfonodos mediastínicos mayores de 10 mm. No se observan lesiones óseas de aspecto agresivo.
Impresión diagnóstica: Hallazgos tomograficos posibles de observar en neumonía viral covid 19, sin embargo, inespecíficos pueden ser también observados en otras patologias. Dilatación del tronco arteria pulmonar, que puede estar en contexto de hipertensión pulmonar. Leve derrame pericárdico.